Hallazgos: Tráquea y bronquios fuentes permeables. Engrosamiento parietal del árbol bronquial. Bronquiectasias en el segmento anterior del LSD con contenido hipodenso intraluminal y atelectasia de este mismo segmento. Focos de relleno alveolar en los segmentos basales del LII, confluentes en el segmento anteromedial. Disminución de volumen, leve retículo, atelectasias subsegmentarias y bronquielectasias en lóbulos inferiores, reflejando leves cambios fibróticos. Superficies pleurales y pericardio sin alteraciones. Grandes vasos mediastínicos de calibre y trayecto normales. Ateromatosis cálcica aórtica y de vasos supra aórticos, con placas irregulares en la aorta descendente. No se observan flaps de disección ni hematomas intramurales. Arterias bronquiales levemente dilatadas hasta 2.5 mm, particularmente la derecha. Fina arteria bronquial accesoria izquierda que nace de la subclavia. Corazón de tamaño normal. Calcificaciones coronarias. Algunos linfonodos mediastínicos calcificados, de tamaño normal. Hernia hiatal por deslizamiento. Calcificaciónes periarticulares en las partes blandas de ambos hombros. No se observan lesiones óseas traumáticas ni destructivas en el esqueleto toráxico.
Impresión: Focos de relleno alveolar el LII. Atelectasia cicatricial y Bronquiectasia con contenido hipodenso en el LSD. Leve dilatación de arteria bronquial derecha. Leves cambios fibróticos bibasales. Ateromatosis cálcica aorto-coronaria y de vasos supra aórticos.